Hallazgos:
Tráquea y bronquios principales permeables. El nódulo de la región central del lóbulo inferior izquierdo en ubicación peribronquial mide 11 mm (imagen 90). Los bronquios adyacentes se observan permeables, sin contenido endobronquial y ha desaparecido el foco en vidrio esmerilado hacia distal. Un nódulo periférico del lóbulo inferior izquierdo mide 3 mm (imagen 108). El resto de los nódulos visibles también ha disminuido de tamaño, y no han aparecido nuevos nódulos pulmonares. Las adenopatías en el hilio izquierdo han disminuido de tamaño, a modo de ejemplo una de ellas (imagen 72) mide 10 mm versus 16 mm en estudio previo. No se demostró derrame pleural, pericárdico ni lesiones óseas sospechosas.

Impresión diagnóstica:
Control de enfermedad neoplásica diseminada que muestra disminución de tamaño de las lesiones secundarias pulmonares, y ganglios de hilio pulmonar izquierdo lo que es compatible con respuesta parcial.